TC de tórax

Hallazgos:
Examen técnicamente adecuado, con buena opacificación de la arteria pulmonar y sus ramas. No se observan defectos de llene en el árbol arterial pulmonar compatibles con trombos. Tronco de la arteria pulmonar de 29 mm de diámetro. Aumento de tamaño cardíaco, a expensas del VI, con relación VD/VI < 1. Calcificaciones coronarias. Vía aérea principal permeable, con engrosamiento difuso de las paredes bronquiales. Enfisema pulmonar paraseptal y centrolobulillar confluente. Nódulos de aspecto sospechoso, descritos en examen previo, en el segmento superior del lóbulo inferior izquierdo y en el segmento basal lateral del lóbulo inferior derecho. Leve derrame pleural bilateral mayor a izquierda. Ateromatosis aórtica y de vasos supraaórticos, algunas placas de aspecto vulnerable. Dilatación sacular de la aorta descendente y del arco aórtico, con un diámetro máximo de 50 mm. No se observaron adenopatías No se observa fracturas. Resto del examen sin cambios.

Impresión diagnóstica:
Examen sin evidencias de tromboembolismo pulmonar. Derrame pleural bilateral mayor a izquierda. Nódulos pulmonares en lóbulos inferiores, de aspecto sospechoso. Extensa enfermedad ateromatosa aortocoronaria, con placas de aspecto vulnerable en aorta descendente y aneurisma sacular del arco aórtico. Signos de incipiente EPD en el LID